TC DE TÓRAX

HALLAZGOS:
Árbol traqueo-bronquial principales permeables. Pulmones sin imágenes de condensación. No se observa nódulos mayores a 4 mm Pequeña opacidad en banda en el segmento laterobasal del lóbulo inferior derecho. Pequeño nódulo calcificado en el segmento superior de lóbulo inferior izquierdo, benigno. Leve enfisema bilateral de distribución centrolobulillar. Superficies pleurales sin alteraciones Silueta cardiaca de tamaño normal. Reservorio de quimioterapia en plano subcutáneo infraclavicular izquierdo con extremo distal insinuado en vena cava superior. Grandes vasos mediastínicos de trayecto y calibre conservados. Linfonodos mediastínicos de tamaño normal. Pequeños nódulos hipodensos en la glándula tiroides. Esqueleto torácico sin lesiones de aspecto agresivo.

IMPRESIÓN DIAGNÓSTICA:
Examen sin evidencia de diseminación torácica de su patología de base Leve enfisema pulmonar